Informe de TC de tórax
Hallazgos: Examen técnicamente adecuado, con buena opacificación de la arteria pulmonar y sus ramas. Defectos de llene central y dilatación compatibles con trombosis que compromete la arteria pulmonar derecha, con extensión hacia sus ramas lobares, segmentarias y subsegmentarias, y las ramas segmentarias lingular y basales izquierdas, con extensión subsegmentaria. Tronco de la arteria pulmonar de 17 mm de diámetro. Relación VD/VI < 1. Ambos valores en rango normal. Restantes vasos mediastínicos sin alteraciones. Corazón de tamaño normal. No se observa derrame pericárdico. No se observan linfonodos mediastínicos aumentados de tamaño. Árbol traqueo-bronquial principal permeable. Pequeños focos de opacidad en vidrio esmerilado periféricas basales posteriores izquierdas. No se observa derrame pleural. Esqueleto torácico sin lesiones óseas destructivas.
Impresión: Tromboembolismo pulmonar agudo sin signos de sobrecarga cardiaca. Opacidades en vidrio esmerilado basales izquierdas, posiblemente de origen hemorrágico.